Hallazgos:
Artefacto de movimiento respiratorio. Adecuado contraste de arteria pulmonar y ramas principales. No se observa defecto de llene sugerentes de trombos. El tronco de la arteria pulmonar mide aproximadamente 31 mm. Corazón de tamaño normal, con una relación VD-VI menor a 1. Aorta torácica permeable y de calibre conservado. Linfonodos mediastínicos de tamaño normal. Vía aérea principal permeable. Algunas opacidades de relleno alveolar y en vidrio esmerilado peribroncovasculares y en la periferia de los lóbulos superior e inferior derechos e inferior izquierdo. Algunas opacidades nodulares centrolobulillares en el lóbulo medio. No se observan derrame pleural ni neumotórax. Nódulo hipodenso en el lóbulo tiroideo derecho, de 7 mm.

Impresión:
Examen sin evidencias de tromboembolismo pulmonar. Pequeñas opacidades parenquimatosas pulmonares bilaterales mayores a derecha posiblemente de naturaleza infecciosa y algunos signos de bronquiolitis en el lóbulo medio. Pequeño nódulo tiroideo derecho.